Informe de TC de tórax

Hallazgos:
Adecuada opacificación de la arteria pulmonar y sus ramas principales. Discreto defecto de llenado central en la rama segmentaria apical del lóbulo superior derecho. Tronco de la arteria pulmonar de calibre conservado. Relación VD / VI menor a 1. Restantes grandes vasos del mediastino de calibre conservado. Ateromatosis aortocoronaria. By-pass coronario. Linfonodos mediastínicos de tamaño normal. Moderado derrame pleural bilateral. Moderado enfisema pulmonar centrolobulillar y paraseptal. Opacidades en vidrio esmerilado bilaterales de predominio apical, posiblemente traduciendo compromiso inflamatorio y/o infeccioso. No se observan nódulos de aspecto sospechoso. Suturas metálicas en esternón.

Impresión:
Tromboembolismo pulmonar en rama segmentaria apical del lóbulo superior derecho. No hay signos de sobrecarga ventricular derecha. Hallazgos sugerentes de compromiso inflamatorio y/o infeccioso pulmonar bilateral, predominantemente en ambos ápex. Moderado enfisema pulmonar. Moderado derrame pleural bilateral. Ateromatosis aortocoronaria.